TOMOGRAFÍA COMPUTADA DE TÓRAX
DESCRIPCIÓN DE HALLAZGOS: Árbol traqueobronquial principal permeable. Grandes vasos mediastínicos de trayecto y calibre normal. Ateromatosis aórtica, con algunas calcificaciones parietales. Los nódulos pulmonares visualizados en examen previo no presentan variaciones significativas en este control. No han aparecido otros nódulos. No se observan focos de condensación ni derrame pleural. Algunas imágenes quísticas subpleurales izquierdas, la mayor de ellas de 24 mm en el segmento basal posterior del lóbulo inferior, sin cambios. No se observa linfonodos mediastínicos aumentados de tamaño. Corazón de tamaño normal.
IMPRESIÓN: Pequeños nódulos pulmonares bilaterales sin cambios. Ateromatosis cálcica aórtica.